Hallazgos:
Tubo traqueal con extremo distal a 20 mm de la carina. Árbol traqueobronquial principal permeable. Focos de condensación que comprometen los segmentos posteriores del lóbulo superior derecho y leve en los lóbulos inferiores en forma bilateral mayor a izquierda, asociados con atelectasias en ambas bases. Superficies pleurales y pericardio sin alteraciones. Corazón de tamaño normal. Grandes vasos mediastínicos de trayecto de calibre normal. No se identifican linfonodos mediastínicos mayores de 10 mm. No se observan lesiones óseas de aspecto agresivo.

Impresión:
Focos de condensación en los segmentos posteriores.